Informe de TC de tórax

Hallazgos:
Tráquea y bronquios principales permeables. Parénquima pulmonar sin alteraciones. No se observa condensación, nódulos pulmonares ni compromiso intersticial. Superficies pleurales y pericardio sin alteraciones. Corazón de tamaño normal. Disminución de tamaño del componente quístico del conglomerado de adenopatías necróticas, ubicadas en el mediastino anterior, actualmente mide 21 mm (en examen previo mide 28 mm a nivel de la arteria pulmonar). Aumento de tamaño del componente sólido ubicado en el polo superior, mide 24 mm. No se observan adenopatías mediastínicas mayores de 10 mm. En especial las adenopatías paratraqueales derechas y supraclaviculares han disminuido de tamaño hasta 6 mm y 5 mm respectivamente (previamente medían 11 y 25 mm respectivamente). Grandes vasos mediastínicos de calibre y trayecto conservado. La aorta ascendente mide 25 mm y la descendente 18 mm. El tronco de la arteria pulmonar mide 24 mm. Esqueleto torácico sin alteraciones.

Impresión:
Control de linfoma, con disminución del tamaño del componente quístico del mediastino anterior y de las adenopatías mediastínicas y supraclaviculares descritas en TC previo. Aumento de tamaño del componente sólido del mediastino anterior, no pudiendo precisar si es tejido normal o tímico.